Informe de TC de tórax
Hallazgos: Árbol tráqueo-bronquial principal permeable. Grandes vasos mediastínicos de trayecto y calibre normal. Condensación en segmentos basales de LID con broncograma aéreo con disposición perilobulillar y disminución de volumen. Se ha retirado tubo de drenaje pleural derecho. Derrame pleural leve, laminar a derecha asociado a engrosamiento pleural y escasas burbujas de gas en su espesor. No se observa linfonodos mediastínicos aumentados de tamaño. Corazón de tamaño normal.
Impresión diagnóstica: Condensación basal derecha de aspecto atelectásico. Leve derrame pleural derecho asociado a engrosamiento pleural.